Antecedentes:
CA colorrectal. Quimioterapia.

Hallazgos:
Tráquea y bronquios permeables, de calibre conservado. Parénquima pulmonar sin focos de condensación ni nódulos sospechosos. Reticulado subpleural asociado a ocupación del espacio aéreo y engrosamiento pleural en la regiones medias y superiores, con bronquiolectasias, de predominio apical. No se observa derrame pleural. Grandes vasos del mediastino de trayecto y calibre conservado. Vía venosa con extremo en vena cava superior. Corazón de tamaño normal. No se observan linfonodos hiliares o mediastínicos aumentados de tamaño. Lesión esclerótica del cuerpo vertebral de T2, sin compromiso cortical. Engrosamiento nodular mal delimitada en la base en que la pared torácica derecha intramuscular, que desplaza los músculos intercostales, de aspecto no agresivo.

Impresión:
Lesión esclerótica del cuerpo vertebral de T2, inespecífica. Cambios fibrosos de la regiones superiores que puede estar en contexto de una fibroelastosis pleuropulmonar.